Hallazgos:
Árbol traqueo-bronquial principal permeable. Pulmones sin imágenes de condensación. Tenues opacidades reticulares subpleurales en el segmento anterior del lóbulo superior izquierdo y en menor medida en la língula, compatibles con secuelas de neumonitis actínica, sin variaciones significativas. No se observa nódulos pulmonares mayores de 5 mm. Superficie pericárdica sin alteraciones. No se observa derrame pleural. Corazón de tamaño normal. Grandes vasos mediastínicos de trayecto y calibre normales. Mínima ateromatosis calcificada aórtica. No se observa linfonodos mediastínicos aumentados de tamaño. El linfonodo de la región cervical inferior izquierda muestra progresiva disminución de tamaño, mide actualmente 5 mm (previamente de 8 mm). Tiroides de tamaño normal. Se ha hecho evidente un nódulo hipodenso en el lóbulo izquierdo de 7 mm. Reservorio de quimioterapia pectoral derecho, con catéter cuyo extremo distal se ubica en vena cava superior. Esclerosis del arco anterior de la octava costilla izquierda, sin un de rasgo de fractura evidente ni cambios respecto estudio previo. No se observa otras lesiones traumáticas ni infiltrativas en el esqueleto torácico.

Impresión diagnóstica:
Esclerosis del arco anterior de la octava costilla izquierda, sin rasgos evidentes de fractura ni cambios respecto a estudio previo. Pequeño nódulo tiroideo izquierdo.